TC de tórax
Hallazgos: Tráquea y bronquios principales permeables, tubo traqueal bien posicionado. El parénquima pulmonar exhibe un compromiso difuso caracterizado por aumento de la densidad en vidrio esmerilado, áreas de consolidación, engrosamiento de septos inter lobulillares y del intersticio axial, hay un mayor compromiso de lóbulos superiores, con respeto relativo de los senos costofrénicos. No hay alteración de la arquitectura pulmonar o bronquiolectasias que indiquen fibrosis actual. Moderado derrame pleural bilateral. Adenopatías mediastínicas paratraqueales en la región subaórtica. Vía venosa yugular derecha y subclavia izquierda, con extremo a nivel de la vena cava superior.
Impresión diagnóstica: Extensas opacidades pulmonares bilaterales y simétricas, compatibles con diagnóstico de referencia de distress respiratorio, asociado a un derrame pleural de leve cuantía bilateral. Adenopatías mediastínicas, posiblemente reactivas.